INFORME DE TC DE TÓRAX
HALLAZGOS: Árbol traqueo-bronquial principal permeable. Extenso enfisema centrolobulillar y panlobulIar bilateral, mayor en la regiones medias y superiores No se observa imágenes de condensación Nódulos pulmonares completamente calcificados bilaterales, benignos. No se observa nódulos mayores a 5 mm Opacidades reticulares periféricas bilaterales y escaso engrosamiento de septos interlobulillares, de predominio hacia los lóbulos inferiores. No se observa panalización. No se observa derrame pleural ni pericárdico. Corazón de tamaño normal. Grandes vasos mediastínicos de calibre conservados. Tortuosidad de aorta descendente. Ateromatosis aortocoronaria. Esqueleto torácico sin lesiones traumáticas ni infiltrativas. Hernias de bochdalek, con contenido adiposo bilateral.
IMPRESIÓN: Examen sin hallazgos sugerentes diseminación en el tórax Extenso enfisema pulmonar. Opacidades reticulares periféricas basales inespecíficas. Ateromatosis aorta-coronaria